Tomografía computada de tórax
Hallazgos: Traquea y bronquios principales permeables, de calibre conservado. Signos de enfermedad pulmonar difusa, caracterizados por densidad reticular intralobulillar de predominio subpleural y en lobulos inferiores, asociado a bronquiectasias y bronquielectasias por traccion y leve engrosamiento de cisuras y septos interlobulillares. Hallazgos estables respecto a examen previo. Leve enfisema paraseptal en lobulos superiores. No se observa panalizacion. No se observan focos de condensacion ni nodulos. Vasos mediastinicos de calibre conservado. La arteria pulmonar mide 25 mm, la aorta ascendente 31 mm y la descendente 26 mm. Calcificaciones parietales aorticas y de arterias coronarias. Linfonodos mediastinicos aumentados de tamaño, hasta 10 mm de diametro menor. Pleura y pericardio sin alteraciones. Corazon de tamaño normal. Estructura osea sin alteraciones significativas.
Impresión: Enfermedad pulmonar difusa con elementos de fibrosis y leve enfisema, estables. Ateromatosis calcica de aorta y arterias coronarias.